TC de tórax
Hallazgos: Vía aérea principal permeable. Extenso compromiso pulmonar multifocal bilateral en todos los lóbulos, caracterizado por vidrio esmerilado y focos de condensación de distribución predominantemente periférica, en las regiones superiores predomina el vidrio esmerilado y en las regiones basales las condensaciones; el compromiso pulmonar se estima en aproximadamente un 75%. Leve enfisema pulmonar paraseptal. No se observa derrame pleural. Grandes vasos mediastínicos de calibre normal. Corazón de tamaño normal. Adenopatía paratraqueal superior derecha de 11 mm. Sin lesiones óseas de carácter agresivo. Disminución difusa de la densidad hepática.
Impresión diagnóstica: Neumonía multifocal extensa, con patrón altamente sugerente de covid 19. Adenopatía paratraqueal superior derecha. Enfisema pulmonar. Esteatosis hepática difusa.